Tomografía computada de tórax

Hallazgos:
Insuflación pulmonar adecuada. Los pequeños nódulos pulmonares visibles en Tac previo no han variado. En el segmento anterior del lóbulo superior derecho ha aparecido un pequeño foco de condensación en relación a bronquiectasias cilíndricas. Enfisema pulmonar. Árbol traqueo bronquial permeable. No se observan linfonodos mediastínicos aumentados de tamaño. Cámaras cardiacas de tamaño normal. Calcificaciones en las paredes aórticas y de la válvula aórtica. Calcificaciones en arterias coronarias.

Impresión:
Pequeños nódulos pulmonares estables en tamaño. Pequeño foco de condensación en el segmento anterior del lóbulo superior derecho en relación a unas bronquiectasias, posiblemente de origen infeccioso.